Informe de TC de tórax
Hallazgos: Examen técnicamente limitado por artefacto de movimiento. Árbol traqueo-bronquial principal permeable. Persiste sin cambios significativos el engrosamiento bronquial bilateral difuso, así como también el traqueocele y bronquioceles de bronquios principales descritos previamente. Atelectasias bibasales subsegmentarias. Opacidades reticulares periféricas bilaterales de predominio basal, asociado a algunas bronquiolectasias por tracción. No se identifica panalización. el patrón de llene distribución heterogénea. No se observan signos inflamatorios, atrapamiento aéreo o micronódulos. Se observa leve disminución de las opacidades en vidrio esmerilado parcheadas de los lóbulos superiores y resolución del foco de condensación en el lóbulo superior izquierdo. Superficies pleurales y pericardio sin alteraciones. Cardiomegalia. Grandes vasos mediastínicos de trayecto normal. Tronco de la arteria pulmonar mide 31 mm de calibre. Electrodos marcapasos en aurícula y VD. Cambios post cirugía de revascularización miocárdica. Masa mediastínica paratraqueal derecha de 5,6 x 3,7 cm, de contornos bien delimitados, que posiblemente corresponde a un conglomerado de adenopatías Linfonodo paraaórtico izquierdo levemente aumentado de tamaño. No se observan lesiones óseas destructivas o infiltrativas. Suturas metálicas esternales.
Impresión: Enfermedad pulmonar intersticial difusa, con signos de fibrosis, con patrón de neumonía intersticial usual. Resolución de opacidades en vidrio esmerilado y foco de condensación superior izquierdo. Masa mediastínica paratraqueal superior derecha. Resto del estudio sin cambios significativos.